Informe de TC de tórax
Descripción de hallazgos: Presencia de artefactos por movimiento respiratorio que degradan la calidad de la imagen. Leve dilatación de la aorta ascendente de 40 mm. Aorta descendente de trayecto tortuoso, con extensa ateromatosis parietal, con algunas placas calcificadas aisladas. Tronco de la arteria pulmonar de 27 mm de diámetro. Corazón de tamaño discretamente aumentado. Calcificaciones de los anillo valvular aórtico. Calcificaciones parietales coronarias. No se observa derrame pericárdico. No se identifica linfonodos mediastínicos aumentados de tamaño. Árbol traqueo-bronquial principal permeable. Parénquima pulmonar sin imágenes de condensación ni nódulos. Tenues opacidades en vidrio esmerilado hacia los segmentos posteriores y basales de ambos pulmonares, hallazgos en posible contexto de hipoinsuflación. Bandas atelectásicas subsegmentarias bibasales de aspecto residual. Quistes pulmonares aislados bilaterales, el mayor de 16 mm en el segmento basal anteromedial del LII. Hemidiafragma izquierdo ascendido. Cambios degenerativos multisegmentarios de la columna dorsal, con aplastamiento de los cuerpos vertebrales de T6, T8, T11, T12 y L1. Dilatación de la vía biliar intra y extrahepática, que mide hasta 14 mm a nivel del colédoco, y del segmento proximal del Wirsung pancreático, sin un factor obstructivo evidente.
Impresión: Ateromatosis aortocoronaria. Leve cardiomegalia con calcificaciones del anillo valvular aórtico. Bandas atelectásicas subsegmentarias bibasales. Quistes pulmonares bilaterales. Ascenso del hemidiafragma izquierdo. Cambios degenerativos multisegmentarios de la columna dorsal, con aplastamiento de los cuerpos vertebrales de T6, T8, T11, T12 y L1. Dilatación de la vía biliar intra y extrahepática, sin un factor obstructivo evidente.